Hallazgos:
Patrón reticular intralobulillar, con zonas de atenuación en vidrio esmerilado, de distribución preferentemente periférica y hacia las bases pulmonares, con algunas bronquiectasia por tracción. Persisten algunas pequeñas formaciones quísticas en el espesor de este compromiso, sin características de panal. Al comparar con examen previo se observa un leve aumento del vidrio esmerilado y de los cambios fibrosos Árbol tráqueo-bronquial principal permeable. Grandes vasos mediastínicos de trayecto y calibre normal. Tronco de arteria pulmonar mide 21 mm. Aorta ascendente mide 28 mm y la aorta descendente 24 mm. Con algunas placas de ateroma calcificadas a nivel del arco aortico. No se observa derrame pleural. No se observa linfonodos mediastínicos aumentados de tamaño. Corazón de tamaño normal. Leve cantidad de líquido pericárdico.

Impresión:
Enfermedad pulmonar difusa con vidrio esmerilado como patrón predominante y algunos elementos de fibrosis, con leve progresión respecto a examen de enero del 2010. Considerar dentro de los diagnósticos diferenciales principales una NSIP o neumonía descamativa.